TC DE TÓRAX

HALLAZGOS:
Examen técnicamente adecuado, con buena opacificación de la arteria pulmonar y sus ramas. Se aprecia efecto de llene asociado a dilatación de las ramas segmentarias de la arteria pulmonar para el segmento basal posterior y basal lateral derechos. Tronco de la arteria pulmonar de 26 mm de diámetro. Cámaras cardiacas de tamaño conservado, con relación VD/VI < 1. Pequeña cantidad de líquido pericárdico. Grandes vasos mediastínicos de trayecto y calibre normal. Ateromatosis calcificada aórtica. No se observan linfonodos mediastínicos aumentados de tamaño. No se observa derrame pleural de cuantía significativa. Tráquea y bronquios principales permeables. En los segmentos basal posterior y basal lateral derecho se aprecian áreas de condensación y zonas de vidrio esmerilado irregulares, algunas de ellas de forma triangular y base pleural, compatibles con infarto y/o hemorragia pulmonar. Atelectasias subsegmentarias bilaterales de predominio lóbulos inferiores. Enfisema pulmonar centrolobulillar. No se identifican nódulos mayores de 5 mm. Esqueleto torácico sin lesiones traumáticas ni destructivas evidentes.

IMPRESIÓN:
Tromboembolismo pulmonar agudo en las ramas segmentarias para el segmento basal posterior y basal lateral derechos, que determina infarto y/o hemorragia en los mismos segmentos. Sin evidencia de sobrecarga derecha. Enfisema pulmonar. Atelectasia subsegmentarias bilaterales.